Informe de TC de tórax
Hallazgos: Árbol traqueo-bronquial principal permeable. Extensa condensación con broncograma aéreo asociada a imágenes en vidrio esmerilado que compromete los segmentos basales anteromedial y lateral del lóbulo inferior izquierdo. en el resto del parénquima no se observan focos de condensación o nódulos mayores de 3 mm. Leve derrame pleural izquierdo. Pericardio sin alteraciones. Corazón aumentado de tamaño secundario a aumento de tamaño de las cavidades izquierdas, particularmente el ventrículo. Stent coronario de la DA. Ateromatosis cálcica coronaria. Grandes vasos mediastínicos de trayecto y calibre normales. Linfonodos hiliares y mediastínicos levemente aumentados de tamaño. Esqueleto torácico sin lesiones.
Impresión diagnóstica: Extensa condensación en el lóbulo inferior izquierdo que plantea el diagnóstico de neumonía. Derrame pleural marginal izquierdo. Cardiomegalia. Ateromatosis cálcica coronaria. Se sugiere controlar.